Informe de TC de tórax
Descripción de hallazgos: Árbol traqueo- bronquial principal permeable. Enfermedad pulmonar difusa caracterizada por focos parcheados de atenuación en vía esmerilado de distribución aleatoria ( central y periférica ), escasas imágenes reticulares y algunas imágenes de bronquiectasias por tracción. No se observa panal. El compromiso presenta discreto aumento con respecto a examen previo. Opacidad focal mixta de 9 mm en el segmento posterior del LSD, no visible en examen previo. Bronquiectasias centrales en ambos lóbulos superiores y segmento superior del lóbulo inferior derecho. Escasas imágenes de enfisema paraseptal. No se observa derrame pleural . No se observa adenopatías mediastínicas. Corazón de tamaño normal. No hay derrame pericárdico. Calcificaciones en arteria coronaria Esqueleto torácico sin lesiones traumáticas ni destructivas. Quiste renal izquierdo sin cambios.
Impresión diagnóstica: Enfermedad pulmonar intersticial con elementos de fibrosis (patrón inconsistente con UIP), con leve progresión respecto a estudio previo. El compromiso de parénquima pulmonar, sumado a compromiso de la vía aérea y probablemente vascular (dilatación de arteria pulmonar) es compatible con enfermedad pulmonar asociado a colagenopatía. Opacidad focal mixta en el segmento posterior del lobulo superior derecho que se sugiere controlar.